INFORME DE TC DE TÓRAX

HALLAZGOS:
Traquea y bronquios principales permeables. Áreas parchadas en vidrio esmerilado asociado a engrosamiento septal en lóbulo superior izquierdo, língula y en menor medida en los segmentos basales superiores ambos inferiores con patron tipo “crazy paving”. Superficies pleurales lisas, sin derrame pleural. Grandes vasos mediastínicos de trayecto y calibre conservado. Placas de ateroma calcificadas en aorta torácica y arterias coronarias. Corazón de tamaño normal. Pericardio sin alteraciones. No observo linfonodos mediastínicos mayores de 10mm.

IMPRESIÓN DIAGNÓSTICA:
Áreas en vidrio esmerilado bilaterales con patron tipo crazy paving que dentro de los diagnosticos diferenciales se puede incluir origen infeccioso (incluyendo genemnes atipicos), focos de hemorragia o NSIP